Informe de TC de tórax
Hallazgos: Se obtuvo una representación adecuada con la inyección de contraste endovenoso del territorio correspondiente al tronco de la arteria pulmonar y sus ramas intrapulmonares. El tronco de la arteria pulmonar es de calibre normal (2,4 cm). No hay defectos de llene que sugieran presencia de trombos a nivel de ramas centrales ni periféricas de la arteria pulmonar. No hay dilatación del ventrículo derecho. La aorta torácica es de calibre normal, con leve calcificación parietal. El corazón es de tamaño normal. Existe bronquiectasias cilíndricas en ambos lóbulos inferiores, asociadas a áreas de atrapamiento aéreo, y un foco de consolidación peribronquial en el segmento basal posterior del lóbulo inferior izquierdo. También hay bandas atelectásicas en los lóbulos superiores. El esófago torácico es de calibre normal presentando un divertículo anterior en la región subcarinal, que contiene gas y restos alimentarios, mide 29 mm. No observo adenopatías mediastínicas, hiliares, ni axilares. No hay derrame pleural ni derrame pericárdico.
Impresión diagnóstica: Sin evidencias de tromboembolismo pulmonar actual. Bronquiectasias en lóbulos inferiores, atelectasias bilaterales y pequeño foco de condensación del lóbulo inferior izquierdo. Divertículo esofágico en la región subcarinal. Ateromatosis aórtica.